Hallazgos: Examen con buena opacificación de la arteria pulmonar y sus ramas, pero con artefacto de movimiento. No se observan defectos de llene en el árbol arterial pulmonar compatibles con trombos. Tronco de la arteria pulmonar de 30 mm de diámetro, asociado a dilatación de ambas ramas hacia distal. Corazón aumentado de tamaño. Grandes vasos mediastínicos sin alteraciones. No se observan linfonodos mediastínicos aumentados de tamaño. Superficies pleurales y pericardio sin alteraciones. Árbol traqueo-bronquial principal permeable, con abundante secreciones traqueales ocupando parte del lumen, conformando un pequeño nivel hidroaéreo. Pulmones adecuadamente insuflados, con áreas atelectásicas y broncograma aéreo a nivel de los segmentos lingular inferior y basal posterior izquierdo, asociado a engrosamiento peribroncovascular de los mismos segmentos. Leve derrame pleural a izquierda. Esqueleto torácico sin lesiones. Hígado disminuido de tamaño, con prominencia de lóbulo caudado y contornos algo nodulares.
Impresión: Examen sin evidencias de tromboembolismo pulmonar. Aumento del diámetro de la arteria pulmonar y sus ramas principales, sugerente de hipertensión pulmonar. Cardiomegalia global. Bandas atelectásicas lingular y basal posterior izquierda. Leve derrame pleural izquierdo. Signos de daño hepático crónico.